TOMOGRAFÍA COMPUTADA DE TÓRAX

DESCRIPCIÓN DE HALLAZGOS:
La aorta torácica presenta un calibre normal en todos sus segmentos. Múltiples placas ateromatosas parcialmente calcificadas en el cayado aórtico, aorta descendente y vasos supraaórticos. No se identifica flap de disección, hematomas ni estenosis significativa. Las medidas aproximadas de la aorta torácica son: - Anillo aórtico 27 mm - Porción sinusal 39 mm - Unión sinotubular 31 mm - Aorta ascendente tubular 34 mm - Arco 28 mm - Istmo 27 mm - Aorta a nivel del diafragma de 26 mm. Tronco de la arteria pulmonar de 23 mm de diámetro. Corazón de tamaño normal. Pericardio sin alteraciones. Calcificaciones en arterias coronarias y en los velos de la válvula aórtica. No se observa linfonodos mediastínicos mayores de 10 mm. Superficies pleurales y pericardio sin alteraciones. Árbol traqueo-bronquial principal permeable. Leve engrosamiento difuso de las paredes bronquiales, con algunas secreciones en el bronquio lobar derecho. Pulmones sin imágenes de condensación. Dos nódulos de 6 mm en el segmento basal lateral del lóbulo inferior derecho. Leve enfisema pulmonar paraseptal. Esqueleto torácico sin lesiones traumáticas ni destructivas evidentes. Línea pequeño lipoma en vena cava inferior.

IMPRESIÓN DIAGNÓSTICA:
Ateromatosis aórtica, de vasos supraaórticos y coronaria. Nódulos pulmonares derechos, de carácter indeterminado.